TC de tórax

Descripción de hallazgos:
Árbol traqueo bronquial principal permeable. No se observa focos de condensación. No se observan nódulos sospechosos, mayores de 4 mm. Pequeño nódulo de 2 mm en el segmento superior del lóbulo inferior izquierdo (imagen 167). Superficies pleurales y pericardica sin alteraciones. Corazón de tamaño normal. Grandes vasos mediastínicos de calibre y trayecto conservado. Catéter venoso central izquierdo, con extremo distal en vena cava superior. No se observan linfonodos mediastínicos mayores de 10 mm de diámetro menor. Esqueleto torácico sin lesiones traumáticas evidentes.

Impresión:
Examen sin hallazgos de significado patológico.